Descripción de hallazgos:
El aumento de volumen paratraqueal derecho corresponde al tronco arterial braquicefalico y sus ramas que son tortuosos, sin dilatación aneurismatica. Grandes vasos de trayecto normal. La aorta ascendente mide 44 mm y la descendente mide 27 mm. Traquea y bronquios principales permeables, de calibre conservado. Parénquima pulmonar de estructura normal, sin focos de condensación. Varias atelectasias planas y densidades lineales subpleurales de aspecto residual. No se observa derrame pleural. El tronco de la arteria pulmonar mide 27 mm. Corazón aumentado de tamaño.

Impresión:
Arteriosclerosis de aorta ascendente y descendente, tortuosidad de troncos supraorticos. Dilatación de la aorta ascendente. Corazón aumentado de tamaño.